Informe de TC de tórax
Hallazgos: Examen técnicamente adecuado, con buena opacificación de la arteria pulmonar y sus ramas. No se observan defectos de llene en el árbol arterial pulmonar compatibles con trombos. Tronco de la arteria pulmonar de 22 mm de diámetro. Cámaras cardiacas de tamaño conservado, con relación VD/VI < 1. Pericardio sin alteraciones. Grandes vasos mediastínicos sin alteraciones. No se observan linfonodos mediastínicos aumentados de tamaño. Derrame pleural laminar izquierdo. No se observa neumotórax . Árbol traqueo-bronquial principal permeable. Atelectasias bibasales subsegmentarias de mayor magnitud izquierdo. No se identifican imágenes de condensación ni nódulos. Esqueleto torácico visible sin lesiones traumáticas ni destructivas. Leve a moderado neumoperitoneo. Escaso retroneumoperitoneo y vas periportal. Cambios post quirúrgicos en tercio superior del riñón izquierdo.
Impresión diagnóstica: Examen sin evidencias de tromboembolismo pulmonar. Derrame pleural laminar izquierdo Leve a moderado neumoperitoneo y escaso retroneumoperitoneo.